Tomografía computada de tórax

Hallazgos:
Examen limitado por artefacto de movimiento respiratorio. Traquea y vía aérea central permeable. Pulmones de volumen levemente aumentado, con enfisema pulmonar moderado, de distribución homogénea, centro lobulillar y predominio en lóbulos superiores. Nódulo subpleural de 7 mm en el segmento basal lateral del lóbulo inferior derecho. Nódulo de 5 mm alargado en segmento lateral del lóbulo medio. No observo focos de consolidación. En el mediastino no observo adenopatías. Aorta torácica elongada, con calcificación parietal moderada. Corazón levemente aumentado de tamaño. Adenopatías iliacas bilaterales de hasta 7 mm, no confluentes. Arteria pulmonar aumentada de calibre hasta 34 mm.

Impresión:
Moderado enfisema pulmonar. Nódulo pulmonar de aspecto indeterminado. Adenopatías en ambos hilios pulmonares, posiblemente reactivas. Signos de hipertensión pulmonar.